Tomografía computada de tórax
Hallazgos: Árbol traqueobronquial principal permeable. No se observan focos de condensación. Nódulo pulmonar de 3 mm en segmento basal lateral del lóbulo inferior izquierdo y algunos pequeños nódulos periféricos y subpleurales bilaterales de 2 mm. Pequeño foco de fibrosis en el lóbulo inferior derecho en relación a osteofitos vertebrales prominentes. Superficies pleurales y pericárdica sin alteraciones. No se observa derrame pleural. Grandes vasos mediastínicos de trayecto y calibre conservados, presenta ateromatosis cálcica de aorta y coronarias. Cavidades cardiacas de tamaño conservado. Linfonodos mediastínicos de tamaño normal, algunos con calcificaciones.
Impresión: Pequeños nódulos pulmonares de naturaleza indeterminada. Aterioesclerosis aórtica y de arterias coronarias.